TC de tórax
Hallazgos: Árbol traqueo-bronquial principal permeable. No se observa imágenes de condensación ni nódulos sospechosos. Trazas de enfisema centrolobulillar. Superficies pleurales y pericardio sin alteraciones. Corazón de tamaño normal. Grandes vasos mediastínicos de trayecto y calibre normales. Placa hipodensa en el segmento proximal de la arteria subclavia izquierda, no obstructiva. Linfonodo hiliar derecho de 8 mm de diámetro menor. Algunas pequeñas imágenes hipodensas vertebrales y costales, inespecíficas, que se sugiere estudiar en forma dirigida.